TC DE TÓRAX
HALLAZGOS: Tráquea y árbol bronquial principal permeables. Leve engrosamiento bronquial y algunas impactaciones mucosas en la vía aérea distal. No se observa imágenes sugerentes de condensación. Pequeño nódulo pulmonar de 3 mm en el segmento anterior del lóbulo superior derecho (imagen 108), inespecífico, pudiera corresponder a impactación mucosa. No se observa nódulos de carácter sospechoso. No se observa derrame pleural ni neumotórax. Corazón de tamaño normal, no se observa derrame pericárdico. Grandes vasos mediastínicos de trayecto y calibre normal. El tronco de la arteria pulmonar mide 23 mm. Ateromatosis de la aorta descendente y arco aórtico, esté último con calcificaciones parietales. Linfonodos mediastínicos de tamaño normal. Espondilosis dorsal y nódulos de Schmörl multisegmentarios. Sin lesiones óseas agresivas.
IMPRESIÓN DIAGNÓSTICA: Sin evidencia de diseminación secundaria. Ateromatosis aórtica.